DESCRIPCIÓN DE HALLAZGOS:
Árbol traqueo bronquial principal permeable. Grandes vasos mediastínicos de trayecto y calibre normal, con algunas placas de ateromas calcificadas en la aorta. Cambios post actínicos en el lóbulo superior derecho. No se identifican focos de condensación. No se observa derrame pleural ni neumotórax. Linfonodos mediastínicos menores de 10 mm. Corazón de tamaño normal, sin derrame pericárdico.

IMPRESIÓN DIAGNÓSTICA:
Control Ca de mama, sin imágenes sugerentes de implantación secundaria. Cambios postactínicos en el lóbulo superior derecho